Tomografía computada de tórax

Antecedentes: Obs CA de endometrio. Elevado. Tráquea y bronquios permeables, de calibre conservado. Parénquima pulmonar sin focos de condensación ni nódulos sospechosos. Superficies pleurales normales, sin derrame. Grandes vasos mediastínicos de trayecto y calibre normal. Corazón de tamaño normal. No se observan linfonodos mediastínicos son hiliares aumentados de tamaño. No se observan lesiones óseas destructivas.

Impresión:
Examen sin hallazgos sugerentes de compromiso secundario del tórax